Informe de TC de tórax
Hallazgos: Árbol tráqueo bronquial principal permeable. Atelectasia parcial cicatricial del segmento apical del lóbulo inferior derecho, atelectasias subsegmentarias en el lóbulo medio, língula y lóbulos inferiores. No se observa imágenes de condensación. Tres nódulos sólidos de hasta 3 mm en el lóbulo superior derecho (Imágenes 112 - 130 - 148). Nódulo sólido de 2 en el LII, sin cambios y otro menor de 4 mm también sin variaciones. Superficies pleurales y pericardio sin alteraciones. Corazón de tamaño normal. Calcificaciones coronarias y en la válvula aórtica. Grandes vasos mediastínicos de calibre y trayecto habituales. Placas aórticas calcificadas. No se identifican linfonodos mediastínicos aumentados de tamaño. Esqueleto torácico sin lesiones óseas destructivas. Nódulos tiroideos bilaterales.
Impresión diagnóstica: Pequeños nódulos pulmonares bilaterales, sin cambios respecto a estudio previo. Ateromatosis aorto coronaria. Cicatriz parenquimatosa del lóbulo inferior derecho, sin cambios.